Tomografía computada de tórax
Antecedente clínico: Neumonía aspirativa. Obs. neumonía necrotizante. Se cuenta con tomografía de 25 de Agosto para comparar Hallazgos Secreciones en la tráquea. Ha aumentado la extensión de las condensaciones en ambos lóbulos inferiores, asociado disminución de volumen. No se observan evidentes focos de necrosis en este examen sin uso de medio de contraste endovenoso. Leve derrame pleural bilateral sin signos de tabicación. Corazón y grandes vasos sin cambios. No se observan linfonodos hiliares o mediastínicos aumentados de tamaño. Sonda enteral avanzada al abdomen.